Hallazgos: Examen técnicamente adecuado, con buena opacificación de la arteria pulmonar y sus ramas. No se observan defectos de llene en el árbol arterial pulmonar compatibles con trombos. Tronco de la arteria pulmonar de 27 mm de diámetro. Corazón aumentado de tamaño a expensas de cámaras izquierdas. Pericardio sin alteraciones. Grandes vasos mediastínicos sin alteraciones. Ateromatosis aórtica. Se identifica reflujo venoso en las venas suprahepáticas. Árbol traqueo-bronquial principal permeable. Focos de relleno alveolar en vidrio esmerilado de distribución peribroncovascular, de más acentuado en lóbulo superior derecho, asociado a engrosamiento septal fino de ambos campos pulmonares, de predominio en lóbulos superiores, simétricos. Moderado derrame pleural bilateral asociado a atelectasias de los segmentos basales de ambos lóbulos inferiores. Linfonodos mediastínicos aumentados en número, todos menores a 10 mm. Esqueleto torácico sin lesiones traumáticas ni infiltrativas evidentes.
Impresión: Examen sin evidencias de tromboembolismo pulmonar. Signos sugerentes de edema pulmonar, asociado a moderado derrame pleural bilateral. Ateromatosis aórtica.